INFORME DE TC DE TÓRAX
HALLAZGOS: Árbol tráqueo-bronquial principal permeable. Grandes vasos mediastínicos de trayecto y calibre normal. Condensación en segmento basal posterior del lóbulo inferior derecho, heterogénea con áreas hipodensas y brocograma aéreo, de menor tamaño que en estudios previos. Persiste en segmento apical del lóbulo superior derecho, imagen nodular sólida ovalada, espontáneamente hiperdensa, no captante de contraste y asociada a opacidades en árbol en brote, compatible con broncocele. Opacidades en vidrio esmerilado en segmento posterior del lóbulo superior derecho y en segmento superior del lóbulo inferior derecho de menor intensidad que exámenes previos. Atelectasia subsegmentarias en segmentos basales superior y lateral del lóbulo inferior derecho. Atelectasia pasiva segmento basal posterior izquierdo. derrame pleural izquierdo moderado, sin realce pleural. No se observa linfonodos mediastínicos aumentados de tamaño. Corazón de tamaño normal. Hernia de hiato por deslizamiento Bocio y nódulo tiroideo izquierdo sin cambios.
IMPRESIÓN: Remisión parcial de focos de condensación y opacidades en vidrio esmerilado. Broncocele de lóbulo superior derecho. Derrame pleural izquierdo moderado, de menor cuantía que en exámenes previos. Nódulo tiroideo izquierdo.